Informe de TC de tórax
Hallazgos: Árbol tráqueo-bronquial principal permeable. Grandes vasos mediastínicos de trayecto y calibre normal. En particular, no se observa masas u otras alteraciones en el hilio izquierdo. La prominencia del hilio izquierdo en la radiografía está dado por una emergencia en un ángulo más agudo que lo habitual de la arteria pulmonar izquierda. Pulmones bien insuflados, sin sombras de condensación ni nódulos. No se observa derrame pleural. No se observa linfonodos mediastínicos ni hiliares aumentados de tamaño. Corazón de tamaño normal.
Impresión: Examen sin hallazgos patológicos.